INFORME DE TC DE TÓRAX
HALLAZGOS: Vía aérea central permeable. Atelectasia subsegmentarias del lóbulo medio y língula. Tenues opacidades centrolobulillares en lóbulos superiores, consistente con bronquiolitis respiratoria. Nódulo subpleural en lóbulo inferior izquierdo de 5 mm (imagen 191) con características de linfonodo. Acuñamiento vertebral lumbar de L2. Calcificación ateromatosa leve aórtica y coronaria. En la imagen de abdomen superior se observa un nódulo de 20 mm suprarrenal izquierdo con características adenoma.
IMPRESIÓN DIAGNÓSTICA: Signos de bronquiolitis respiratoria. Nódulo pulmonar de aspecto benigno. Adenoma suprarrenal izquierdo. Ateromatosis aórtica y coronaria. Fractura flexo compresiva lumbar